TC de tórax

Hallazgos:
Hacia la ramas subsegmentarias lingulares se identifican defectos de llene lineales, sugerentes de trombo embolismo pulmonar crónico. También se identifican defectos de llene hacia ramas subsegmentarias de los segmentos basales del lóbulo inferior izquierdo y basales posteriores del lóbulo inferior derecho, que podrían estar en contexto de flujo muy lento o corresponder a trombos. Tronco de la arteria pulmonar de 30 mm de diámetro. Cardiomegalia global, con reflujo del medio de contraste hacia las venas hepáticas. No se identifica derrame pericárdico. Linfonodo prevascular prominente de hasta 9 mm en su eje corto, inespecífico. Derrame pleural bilateral, moderado a derecha e hiliares a izquierda. Árbol traqueo-bronquial principal permeable. Leve engrosamiento las paredes bronquiales. Focos de relleno alveolar bibasales. No se observan nódulos sospechosos. Cambios degenerativos de la columna dorsal.

Impresión:
Defectos de llene de las ramas subsegmentarias bibasales, que pueden estar en contexto de flujo muy lento o corresponder a tromboembolismo pulmonar. Signos de tromboembolismo pulmonar crónico de los segmentos lingulares. Severa cardiomegalia. Signos de hipertensión pulmonar. Moderado derrame pleural derecho y leve derrame pleural izquierdo. Focos de relleno alveolar bibasales.